TC de tórax
Hallazgos: Arbol tráqueo bronquial principal permeable. Pulmones sin imágenes de condensación ni nódulos evidentes. Se observan cambios quirúrgicos y algunas imágenes de aspecto quístico de distribución más periférica a nivel del segmento lingular del lóbulo superior izquierdo, que miden hasta 12 mm. Neumotórax izquierdo de leve cuantía estimado en 15% aprox en este estudio. Superficies pleurales y pericardio sin alteraciones, sin evidencias de derrame pleural. Corazón de tamaño normal. Grandes vasos mediastínicos de trayecto y calibre normales. El tronco de la arteria pulmonar mide 24 mm. No se observa linfonodos mediastínicos aumentados de tamaño. Esqueleto torácico sin lesiones.
Impresión: Leve neumotórax izquierdo. Bulas intraparenquimatosas y subpleurales en la língula.